Tomografía computada de tórax

Descripción de hallazgos:
Árbol traqueo bronquial principal permeable. Leve dilatación bronquial cilíndrica basal izquierda sin cambios inflamatorios. No se observan focos de condensación. Nódulo sólido de 7 mm de márgenes poligonales, no calcificado, en el segmento anteromedial del pulmón izquierdo. Banda atelectásica en el segmento medial del lobo medio. Superficies pleurales y pericardio sin alteraciones. Corazón de tamaño normal. Grandes vasos mediastínicos de trayecto y calibre normales. No se observan linfonodos mediastínicos aumentados de tamaño. Esqueleto torácico sin lesiones de aspecto infiltrativo ni destructivo evidente. Leves cambios degenerativos en columna dorsal.

Impresión:
Pequeño nódulo pulmonar izquierdo inespecífico. Se sugiere control tomográfico en 6 a 12 meses.